Hallazgos: Adecuado contraste de la arteria pulmonar y sus ramas principales. No se observa defectos de llene sugerentes de trombos. Tronco de la arteria pulmonar de calibre normal. Corazón de tamaño normal, con adecuada relación entre sus cámaras. Leve derrame pericárdico. Aorta torácica de calibre conservado. No se identifica adenopatías mediastínicas. Leve derrame pleural bilateral, de similar cuantía que en examen previo. Moderado neumotórax bilateral. Se han resuelto las opacidades alveolares en vidrio esmerilado bilaterales confluentes y los focos neumónicos de los lóbulos inferiores, persistiendo cavitaciones en los lóbulos superiores y segmento superior del lóbulo inferior derecho de hasta 20 mm. Los segmentos basales de los lóbulos inferiores presentan extensos neumatoceles de paredes delgadas, sin niveles líquidos en su interior, que miden aproximadamente 15 cm en sus mayores dimensiones en el plano axial. Esqueleto torácico sin lesiones destructivas.
Impresión: Sin evidencias de tromboembolismo pulmonar. Resolución de los focos neumónicos bilaterales. Extensos neumatoceles en lóbulos inferiores. Moderado hidroneumotórax bilateral.